Descripción de hallazgos: TVP de extremidad inferior izquierda, sospecha de tromboembolismo pulmonar. Hallazgos. Adecuado contraste de la arteria pulmonar y sus ramas. No se observa defectos de llenado sugerentes de trombos. Tronco de la arteria pulmonar de calibre normal. Corazón de tamaño normal, no se observa derrame pericárdico. Aorta torácica permeable de calibre normal. No se identifica derrame pleural. Tampoco adenopatías. Vía aérea principal permeable. No se observa focos de condensación ni nódulos sospechosos. Bandas atelectásicas bibasales. Sin lesiones óseas de carácter infiltrativo.
Impresión: Sin evidencia de tromboembolia pulmonar.